TC de tórax
Descripción de hallazgos: Se alcanza adecuada opacificación de la arteria pulmonar, la que no presenta imágenes sugerentes de trombos intra luminales a nivel de su tronco ni sus ramas visibles, alcanza hasta los 2,4 cm de diámetro en su tronco. Se observa vía venosa central ingresando por la región subclavia derecha, con extremo distal acodado en situación extra luminar, inmediatamente ventral a arteria subclavia derecha, con burbujas de gas extra luminar cercano a vía venosa central y región cervical. Engrosamiento y aumento de la densidad de aspecto inflamatorio del tejido adiposo mediastinico y supraclavicular, más evidente a derecha, con burbujas de gas adyacentes a la tráquea y líquido laminar en mediastino derecho. Pulmones adecuadamente insuflados, se observan imágenes de relleno alveolar en el lóbulo medio y en segmentos basales derechos, asociado a engrosamiento del intersticio peri bronco vascular ipsi lateral, esto ultimo posiblemente en continuidad con el proceso inflamatorio mediastinico. Imagen de derrame intra cisural a derecha, de aspecto nodular, que en este estudio angiográfico no se puede descartar la presencia de una masa pleural. Leve derrame pleural bilateral algo mayor a izquierda. Aorta torácica de calibre normal, permeable, con algunas placas de ateroma calcificado a nivel del arco. Árbol traqueo bronquial principal permeable. Colelitiasis y/o vesícula en porcelana.
Impresión diagnóstica: Examen sin evidencias de TEP. Signos de mediastinitis y cambios inflamatorios en regio supraclavicular, mayor a derecha, con vía venosa central en situación extra luminal en región supra clavicular ipsilateral. Imágenes de relleno alveolar y de engrosamiento del intersticio peribroncovascular mayor a derecha, las que pueden estar en un contexto de un proceso inflamatorio infeccioso. Leve derrame pleural bilateral, con imagen sugerente de líquido intra cisural a derecha. Colelitiasis y/o vesícula esclero atrófica.